Informe de TC de tórax

Descripción de hallazgos:
Tráquea y bronquios permeables, de calibre conservado. Parénquima pulmonar de estructura normal, sin focos de condensación, masas ni nódulos mayores de 3 mm. Opacidades de aspecto atelectásico subsegmentario basal izquierdo. Placa pleural calcificada derecha. Grandes vasos de calibre y trayecto conservado. Ateroesclerosis aórtica. Corazón de tamaño normal. Pericardio sin alteraciones. Linfonodos hiliares y mediastínicos de tamaño normal.

Impresión:
Examen sin hallazgos sugerentes de neoplasia intra torácica. Placa pleural derecha calcificada. Ateroesclerosis aórtica.